Descripción de hallazgos:
Árbol traqueo-bronquial principal permeable. No se observa focos de condensación ni nódulos mayores de 5 mm. No se identifica engrosamiento ni derrame pleural. Tampoco hay neumotórax. Corazón de tamaño normal. No se observa engrosamiento ni derrame pericárdico. Grandes vasos mediastínicos de trayecto y calibre conservados. No se visualiza adenopatías hiliares ni mediastínicas. Linfonodos axilares bilaterales levemente aumentados de tamaño, mayor a derecha, hasta 16 mm. Esqueleto torácico sin evidencia lesión ósea traumática ni destructiva.

Impresión:
Pequeñas adenopatías axilares, inespecíficas, mayores a derecha.